Informe de TC de tórax
Descripción de hallazgos: Tráquea y bronquios principales permeables y de calibre normal. Secreciones en el lumen traqueal. No se observan focos de condensación, nódulos ni áreas de atenuación en vidrio esmerilado en el parénquima pulmonar. Banda atelectásica basal derecha. Superficies pleurales normales. Grandes vasos de configuración y calibre normal. Corazón de tamaño conservado. Leve ateromatosis aórtica. No se observan linfonodos mediastínicos o hiliares aumentados de tamaño. Enfisema en la región superior del mediastino rodeando al esófago, a la tráquea y el lecho tiroídeo, donde se observa también un tubo de drenaje. No se visualizan colecciones.
Impresión diagnóstica: Antecedente de vasculitis. Banda atelectásica pulmonar basal derecha. Cambios post quirúrgicos y enfisema subcutáneo en la región inferior del cuello y superior en el mediastino.